Informe de TC de tórax
Hallazgos: Árbol traqueo-bronquial principal permeable. Pulmones adecuadamente insuflados, sin imágenes de condensación. Dos nódulos pulmonares sólidos redondeados, bien definidos, en el lóbulo inferior izquierdo que mide en de hasta 6 mm, sin cambios (imágenes 256 y 294). No se han agregado nuevos nódulos sospechosos. Superficies pleurales y pericardio sin alteraciones. Corazón de tamaño normal. Grandes vasos mediastínicos de trayecto y calibre normales. Sistema ácigos y de algunas afluentes dorsales paravertebrales dilatadas, sin cambios. No se observan linfonodos mediastínicos aumentados de tamaño. Esqueleto torácico sin lesiones traumáticas ni infiltrativas evidentes.
Impresión: Nódulos pulmonares basales izquierdos de aspecto indeterminado, sin cambios. Se sugiere control al año. Circulación venosa colateral por el sistema ácigos, sin cambios.